Tomografía computada de tórax

Hallazgos:
Vía aérea principal permeable, con escasas secreciones hacia región declive. Engrosamiento difuso de las paredes bronquiales, de predominio en lóbulos inferiores, y asociado a bronquiectasias cilíndricas, las cuales presentan impactaciones mucosas en el lóbulo inferior derecho. Atelectasias subsegmentarias bibasales. Se observan nódulos pulmonares bilaterales, inespecíficos, ubicados en: - 4 nódulos de hasta 2 mm en el segmento apicoposterior del lóbulo superior izquierdo. - Nódulo de 2 mm, en el segmento superior de la língula - Nódulo de 6 mm en el segmento antero medial del lóbulo inferior izquierdo (imagen 169). - Nódulo de 3 mm en el segmento posterior del lóbulo inferior derecho. - Nódulo de 3 mm en el segmento apical del lóbulo superior derecho, marginado por tenue halo en vidrio esmerilado. No se observa imágenes de condensación. No se identifica derrame pleural ni derrame pericárdico. Corazón de tamaño normal. Grandes vasos mediastínicos de trayecto y calibre conservado. Ateromatosis cálcica en cayado aórtico y vasos supra aórticos. No se observan adenopatías mediastínicas. Esqueleto torácico sin evidencias de lesiones óseas traumáticas ni destructivas. Osteocondrosis y espondilosis dorsal multisegmentaria.

Impresión diagnóstica:
Signos de enfermedad de la vía aérea central y periférica, con engrosamiento de las paredes bronquiales y bronquiectasias, algunas de las cuales presentan impactación mucosa. Nódulos pulmonares bilaterales, inespecíficos.